INFORME DE TC DE TÓRAX
HALLAZGOS: Traquea y bronquios principales permeables. En el segmento basal lateral del lóbulo inferior izquierdo persiste un nódulo bilobulado, que mide 10 x 8 mm, que no ha variado significativamente. Las otras pequeñas opacidades nodulares descritas en estudio previo tampoco presentan variación. Opacidad subpleural en vidrio esmerilado en los lóbulos inferiores, la cual no se revierte en posición prono, sin variación significativa. Grandes vasos mediastínicos sin alteraciones. Corazón de tamaño normal.
IMPRESIÓN: Nódulos pulmonares, estables respecto a su tamaño. No han aparecido nuevos nódulos. Discreta alteración intersticial del parénquima pulmonar, que ha permanecido estable.